Informe de TC de tórax
Antecedentes: Obs. Neumonía. Patrón intersticial en radiografía reciente.
Hallazgos: Tráquea y bronquios permeables. Engrosamiento bronquial bilateral. Extenso engrosamiento de septos interlobulillares difuso bilateral, de contorno liso y bien definido. Escasas opacidades en vidrio esmerilado distribución central en los lóbulos superiores. Leve derrame pleural bilateral y algunos focos de relleno alveolar en las regiones posteriores de los lóbulos inferiores. Aorta torácica y arteria pulmonar de calibre conservado. Corazón de tamaño normal. Linfonodos mediastínicos levemente aumentados de tamaño. No se ha evidente adenopatías hiliares. Linfonodos cervicales inferiores axilares normales. Estructura ósea sin lesiones destructivas o infiltrativas.
Impresión: Signos de edema pulmonar de predominio intersticial. Leve derrame pleural bilateral. Atelectasia y pequeños focos de relleno alveolar posteriores bilaterales, en relación al derrame.